HALLAZGOS: Arteria pulmonar adecuadamente contrastada de calibre normal. No se observan defectos de llene sugerentes de tromboembolismo pulmonar. Aorta de calibre conservado con algunas placas de ateromas calcificadas en su pared. Corazón aumentado de tamaño. Tráquea y bronquios principales permeables. Se observan adenopatías mediastínicas. No se observan focos de condensación, derrame pleural ni neumotórax. Finas bandas atelectásicas en ambos pulmones. Leve enfisema centro acinar. Lesiones líticas en las plataformas vertebrales del disco T7-T8, plataforma inferior de T9, y plataforma inferior de L1. Las lesiones en el disco T7-T8 se asocian a aumento de partes blandas paravertebral, con refuerzo periférico. Nódulo en la glándula SSRR derecha de 1,7 cm. de diámetro.
IMPRESIÓN DIAGNÓSTICA: Examen negativo para TEP. Los hallazgos descritos en columna dorsal y lumbar son compatibles con espondilodiscitis. Nodulo SSRR derecho.